TC de tórax
Hallazgos: Examen algo limitado por artefactos de movimiento. Numerosos nódulos pulmonares bilaterales, todos menores de 1 cm de diámetro, algunos prexistentes que han aumentado de tamaño y otros nuevos. Arbol traqueobronquial permeable. No se observa linfonodos mediastínicos aumentados de tamaño. Grandes vasos mediastínicos sin alteraciones. Cámaras cardiacas de tamaño normal. No se observa derrame pericardico. Catéter de quimioterapia con su extremo distal en vena cava superior. No se observa derrame pleural. Han aparecido nuevas fracturas costales en hueso patologico.